TC de tórax

Hallazgos:
Tubo endotraqueal en posición adecuada. Catéter yugular derecho con su extremo distal en aurícula derecha. Línea venosa subclavia izquierda con su extremo distal en vena cava superior. No se observa neumotórax. Abundantes secreciones en tráquea distal y bronquios principales. Focos de condensación en LSD (segmento posterior ) y ambos lóbulos inferiores, asociado a algunas densidades centrolobulillares y vidrio esmerilado en el parénquima adyacente. No se observa cavitación. No se observa derrame pleural. Acentuado ascenso de las cúpulas diafragmáticas.

Impresión:
Hallazgos compatibles con neumonía por aspiración.